Tomografía computada de tórax

Descripción de hallazgos:
Examen técnicamente adecuado, con buena opacificación de la arteria pulmonar y sus ramas. No se observan defectos de llene en el árbol arterial pulmonar compatibles con trombos. Tronco de la arteria pulmonar de 23 mm de diámetro. Cámaras cardiacas de tamaño conservado, con relación VD/VI < 1. Grandes vasos mediastínicos sin alteraciones. No se observan linfonodos mediastínicos aumentados de tamaño. Pericardio sin alteraciones. Árbol traqueo-bronquial principal permeable. Tubo orotraqueal con extremo distal a 41 mm de la carina. Focos de condensación basal posterior izquierdo y basal perihiliar derecho. Nódulos en vidrio esmerilado centrolobulillares de predominio en segmentos basales posteriores y leve engrosamiento peribroncovascular. Derrame pleural bilateral, de mayor cuantía a derecha. Espondiloartrosis multisegmentaria.

Impresión diagnóstica:
Examen sin evidencias de tromboembolismo pulmonar. Focos de condensación bilateral, asociados a nódulos en vidrio esmerilado centrolobulillares que puede corresponder a un proceso inflamatorio infeccioso en evolución.. Derrame pleural bilateral.